TC de tórax

Descripción de hallazgos:
Traquea y bronquios principales permeables y de calibre conservado. Leve derrame pleural bilateral asociado a condensación en ambos lóbulos inferiores, levemente mayor a izquierda. No se observan evidencias de laceración pulmonar. No se observa neumotórax. Fracturas costales múltiples izquierdas, algunas de ellas con leve aumento de partes blandas peri-lesional. Discreto enfisema subcutáneo izquierdo en relación a una fractura de la primera costilla. En el mediastino los grandes vasos tienen configuración y calibre normal. No se observan evidencias de colecciones ni sangramiento mediastínico.

Impresión:
Traumatismo de tórax. Fracturas costales múltiples izquierdas. Leve derrame pleural bilateral. Condensación de lóbulos inferiores, de aspecto atelectásico, a izquierda posiblemente asociado contusión pulmonar.